INFORME DE TC DE TÓRAX
HALLAZGOS: Examen técnicamente adecuado, con buena opacificación de la arteria pulmonar y sus ramas. Se observan múltiples defectos de llene en el árbol arterial pulmonar compatibles con trombos, ubicados en las ramas segmentarias para los segmentos basales derechos, ápico posterior del lóbulo superior izquierdo, y segmentos basales inferiores izquierdos. Tronco de la arteria pulmonar de 25 mm de diámetro. Cámaras cardiacas de tamaño conservado, con relación VD/VI < 1. Grandes vasos mediastínicos sin alteraciones. No se observa linfonodos mediastínicos aumentados de tamaño. Pericardio sin alteraciones. Leve derrame pleural derecho. Árbol traqueo-bronquial principal permeable. Algunas bronquiectasias cilíndricas basales posteriores izquierdas, con contenido aéreo. Focos de condensación basales posteriores derechos e izquierdos, periféricos, sugerentes de infartos pulmonares. Atelectasias subsegmentarias bibasales. No se observan nódulos mayores de 5 mm. Esqueleto torácico sin lesiones destructivas ni infiltrativas evidentes.
IMPRESIÓN: Tromboembolismo pulmonar segmentario bilateral de aspecto agudo, asociado a imágenes sugerentes de infartos pulmonares en ambos lóbulos inferiores, sin signos de sobrecarga ventricular actual ni hipertension pulmonar. Atelectasias subsegmentarias bibasales. Leve derrame pleural derecho. Bronquiectasias basales posteriores izquierdas con contenido aéreo.